INFORME DE TC DE TÓRAX
HALLAZGOS: Tráquea y bronquios principales permeables y de calibre conservado. Moderado enfisema pulmonar de predominio centrolobulillar mayor a las regiones superiores de ambos pulmones. En el segmento superior del lóbulo inferior derecho se visualiza un nódulo de 5 mm de diámetro. No se observan otros nódulos. Superficies pleurales normales. Pequeño foco de aumento de densidad del parénquima pulmonar periférico ubicado en el segmento superior del lóbulo inferior izquierdo, inespecífico, que pudiera corresponder a un foco inflamatorio. Grandes vasos de configuración y calibre normal. Ateromatosis aórtica. Corazón de tamaño normal. No se observan linfonodos hiliares o mediastínicos mayores de 10 mm. Glándulas suprarrenales normales.
IMPRESIÓN: Moderado enfisema pulmonar. Pequeño nódulo en el lóbulo inferior derecho de aspecto indeterminado.